TC de tórax

Hallazgos:
Vía aérea principal permeable. No se observa condensaciones ni nódulos pulmonares sospechosos. No se observa derrame pleural. Grandes vasos mediastínicos permeables y de calibre normal. Calcificaciones parietales aórticas y en troncos supraaórticos. Corazón levemente aumentado de tamaño, con leve crecimiento de las cámaras derechas. No se observa derrame pericárdico. Linfonodo paracardíaco derecho de 10 mm. Numerosas varices periesofágicas. Tiroides heterogénea, con pequeños nódulos hipodensos bilaterales. Catéter central yugular izquierdo con extremo distal en vena cava inferior. Esqueleto torácico sin lesiones destructivas.

Impresión:
Varices esofágicas. Cardiomegalia leve. Ateromatosis aórtica. Nódulos tiroideos. Adenopatía paracardíaca derecha.